Tomografía computada de tórax
Hallazgos: Adecuado contraste de la arteria pulmonar y sus ramas, no se observaron defectos de llenado que sugieran trombos. Tronco arterial pulmonar de calibre normal. Corazón de tamaño normal. No se observa derrame pericárdico. Leve mayor tamaño de los focos de vidrio esmerilado del lóbulo inferior izquierdo, língula y lóbulo inferior derecho. No han aparecido condensaciones, neumotórax ni derrame pleural. El resto del examen sin cambios significativos.
Impresión diagnóstica: Sin evidencia de tromboembolismo pulmonar.